Tomografía computada de tórax
Hallazgos: Pulmones bien insuflados. Tráquea y bronquios principales permeables, de calibre conservado. Aumento difuso de la densidad pulmonar con patrón de vidrio esmerilado. Se observa múltiples nódulos bilaterales y áreas de condensación distribuidas principalmente en los segmentos posteriores del lóbulo superior derecho y medial del lóbulo medio derecho, además de los segmentos lingular y basal posterior del lóbulo inferior izquierdo, la mayoría de mayor tamaño que en examen previo, si bien algunas han desaparecido. Se observa además engrosamiento peribronquial severo de predominio perihiliar. Adenopatías paratraqueales derechas de 10 y 12 mm y subcarinal de 11 mm. Adenopatías axilares de hasta 13 mm. Estructuras vasculares permeables. Arteria pulmonar de calibre aumentado, mide 35 mm. Corazón de tamaño normal. No se observa derrame pleural. Masa mediastínica anterior con calcificaciones de 28 x 59 mm.
Impresión: Control de amiloidosis pulmonar con signos de progresión del compromiso parenquimatoso. Adenopatías mediastínicas y axilares sin cambios con respecto a examen anterior. Masa mediastínica anterior de mayor tamaño. Aumento del calibre de la arteria pulmonar.